TC de tórax

Hallazgos:
Vía aérea principal permeable. No se observa focos de condensación. Pequeño nodulo pulmonar de 3 mm en segmento anterior de lóbulo superior derecho. Dos nódulos de 2 mm en segmentos superior y basal lateral del lóbulo inferior derecho. Opacidad pulmonar nodular focal periférica de 9 mm, en el lóbulo medio. Fenómenos atelectásicos, en el lóbulo medio. No se observa derrame pleural. Grandes vasos mediastínicos de calibre y trayecto conservados. Corazón de tamaño normal. Linfonodos mediastínicos de tamaño normal. Pequeñas imágenes escleróticas alargadas en sexto arco costal derecho y cuarto arco izquierdo, inespecíficas.

Impresión:
Opacidad nodular focal y pequeños nódulos pulmonares derechos de naturaleza indeterminadada.